TC de tórax
Hallazgos: Árbol traqueobronquial principal permeable. Engrosamiento parietal bronquial difuso asociado a dilatación bronquial y bronquiolar bilateral. Extensas opacidades en vidrio esmerilado de predominio periférico y hacia las bases, donde se asocian a opacidad reticular intra lobulillar. Nódulo pulmonar sólido de 7 mm del LSD, sin cambios respecto a tomografía previa disponible de año 2017. No se observa derrame pleural ni neumotórax. Corazón de tamaño normal. Calcificaciones coronarias, en el plano valvular aórtico y anillo mitral. No se observa derrame pericárdico Leve dilatación del tronco de la arteria pulmonar, mide 30 mm. Ateromatosis cálcica del arco aórtico, vasos supraaórticos y aorta descendente. Adenopatías subcarinales de hasta 16 mm. No se observa lesiones óseas de aspecto agresivo. Pequeñas calcificaciones mamarias bilaterales. En imagen de abdomen superior se aprecia algunos signos de daño hepático, y colelitiasis.
Impresión: Neumonía multifocal muy extensa, en patrón reportado como típico de COVID 19. Nódulo pulmonar de características benignas. Ateromatosis aortocoronaria , incipiente esclerosis aórtica. Adenopatías mediastínicas, posiblemente reactivas. Signos de daño hepático, colelitiasis.